TOMOGRAFÍA COMPUTADA DE TÓRAX

ANTECEDENTES CLÍNICOS:
Obs tromboembolismo pulmonar.

HALLAZGOS:
En el territorio vascular pulmonar no se observan defectos de llene que sugieran tromboembolismo. El tronco de arteria pulmonar es de calibre normal, mide 29 mm. Corazón con prominencia del VD. La relación VD - VI es mayor de 1. Aorta torácica trayecto y calibre normal. No se observan linfonodos hiliares o mediastínicos aumentados de tamaño. Tráquea y bronquios permeables, de calibre normal. No se observan focos de condensación. Banda parenquimatosa aspecto residual en la base derecha. No se observa derrame pleural. Estructura ósea sin lesiones.

IMPRESIÓN:
Examen sin hallazgos sugerentes de tromboembolismo pulmonar. Aumento de tamaño del VD.